TC de tórax

Hallazgos:
Opacidades de condensación subpleural bilateral, que se ubican en las regiones posteriores en ambos pulmones y en la región basal izquierda. Leve derrame pleural izquierdo. Grandes vasos de configuración y calibre conservado. Corazón de tamaño normal. No se observan linfonodos hiliares o mediastínicos aumentados de tamaño.} En las regiones visibles del cuello se observan cambios quirúrgicos con enfisema en la región superior, y aumento de densidad de las partes blandas, pero sin una colección definida.

Impresión diagnóstica:
Leves condensaciones pulmonares de aspecto atelectásico bilateral. Leve derrame pleural izquierdo. Cambios post quirúrgicos y enfisema subcutáneo en la región del cuello.